TC de tórax
Descripción de hallazgos: Árbol traqueo bronquial principal permeable. No se observan focos de condensación en el parénquima pulmonar. Enfisema paraseptal en ambos lóbulos superiores. Pequeño nódulo paracisural de 2.5 mm en el segmento apico posterior del lóbulo superior izquierdo (imagen 99). No se observa derrame pleural ni neumotórax. Grandes vasos mediastínicos de trayecto y calibre normales. Catéter de quimioterapia en región pectoral izquierda, con su extremo distal en vena braquiocefálica. No se observan linfonodos mediastínicos aumentados de tamaño. Corazón de tamaño normal. No se observa derrame pericárdico. Esqueleto torácico sin alteraciones.
Impresión: Pequeño nódulo pulmonar izquierdo de naturaleza indeterminada. Enfisema pulmonar.